TC DE TÓRAX

DESCRIPCIÓN DE HALLAZGOS:
Tráquea y bronquios principales permeables. Bonquiectasias cilíndricas bilaterales de predominio en lóbulos inferiores. Pulmones adecuadamente insuflados, sin imágenes de condensación. Nódulos pulmonares parcialmente calcificados, de 2 mm a derecha (imagen 149) e izquierda (imagen 166). Enfisema centrolobulillar aislado. Superficies pleurales y pericardio sin alteraciones. Corazón de tamaño normal. Grandes vasos mediastínicos de trayecto y calibre normales. Ateromatosis mixta aórtica con placas de ateroma calcificadas en el origen de la arteria subclavia izquierda, sin estenosis. No se observan linfonodos mediastínicos aumentados de tamaño. Esqueleto torácico sin traumáticas ni destructivas. Hernia hiatal.

IMPRESIÓN:
Bronquiectasias cilíndricas bilaterales. Ateromatosis aórtica. Hernia hiatal.